Hallazgos:
Aorta torácica de calibre normal, con placas de ateroma marginales parcialmente calcificadas. No se identifican imágenes sugerentes de disección, hematoma intramural ni formaciones aneurismáticas. Troncos supraaórticos con placas marginales parcialmente calcificadas, que no determinan estenosis morfológica significativa. El tronco de la arteria pulmonar mide 29 mm. Corazón levemente aumentado de tamaño a expensas de crecimiento auricular izquierdo. Ateromatosis calcificada coronaria. Calcificación de válvula mitral. No se observa derrame pericárdico. Marcapasos bicameral en región pectoral izquierda, con extremo distal de electrodos en aurícula y ventrículo derechos. Linfonodos mediastínicos de tamaño normal. Vía aérea principal permeable. Atelectasia subsegmentaria basal derecha. No se identifican focos de condensación ni nódulos pulmonares sospechosos. Tampoco hay evidencia de derrame pleural. Acuñamiento anterior del cuerpo vertebral de L1 y cambios degenerativos intervertebrales multisegmentarios. Signos de daño hepático crónico. Clips quirúrgicos en lecho vesicular.

Impresión:
Examen sin signos de síndrome aórtico agudo. Ateromatosis aortocoronaria y de vasos supraaórticos calcificada. Leve crecimiento auricular izquierdo y calcificación de la válvula mitral. Atelectasia subsegmentaria basal derecha.